Informe de TC de tórax

Hallazgos:
Árbol tráqueo-bronquial principal permeable. No se observa focos de condensación ni nódulos sospechosos. Superficies pleurales y pericardio sin alteraciones. Corazón de tamaño normal. Grandes vasos mediastínicos de trayecto y calibre normales. Tronco de la arteria pulmonar mide 21 mm. Ateromatosis aortica y coronaria. No se observa linfonodos mediastínicos mayores a 10 mm. Esqueleto torácico sin lesiones traumáticas ni destructivas.

Impresión:
Ateromatosis aórtica y coronaria.